Tomografía computada de tórax
Antecedentes: Atropello.
Descripción de hallazgos: Artefactos de movimiento en las regiones basales que limitan parcialmente la evaluación Tráquea y bronquios permeables. No se observan focos de condensación. Bandas atelectásicas basales bilaterales. Superficies pleurales sin derrame ni neumotórax. Aorta torácica y arteria pulmonar de calibre conservado. Placas de calcio en la pared aórtica y arterias coronarias. Corazón de tamaño normal. No se observan adenopatías hiliares o mediastínicas. Fractura no desplazada del aspecto lateral de la quinta y sexta costilla izquierda, y posible de la séptima (artefactos de movimiento). No se observan colecciones de pared torácica. No se observa líquido libre intraabdominal.
Impresión: Fracturas costales izquierdas. Aterosclerosis aórtica y coronaria.